Descripción de hallazgos: Árbol tráqueo-bronquial principal permeable. Se observan opacidades reticulares subpleurales basales posteriores derechas. Numerosos nódulos sólidos de hasta 6mm, el mayor de ellos en el LID (imagen 104) No se observa derrame pleural. Pericardio sin alteraciones. Corazón de tamaño normal. Grandes vasos mediastínicos de trayecto y calibre normal. Adenopatía paraesofágica derecha de 11mm con centro hipodenso. Linfonodos cervicales izquierdos de hasta 6mm. Nódulo tiroídeo izquierdo hipodenso de 10mm. Esqueleto torácico sin lesiones óseas evidentes.
Impresión: Nódulos pulmonares sólidos de aspecto metastásico. Adenopatía paraesofágica derecha. Opacidades reticulares subpleurales basales derechas inespecíficas. Nódulo tiroídeo izquierdo.